DESCRIPCIÓN DE HALLAZGOS: Arbol tráqueo bronquial principal permeable, con algunas secreciones en bronquio fuente derecho. Engrosamiento de las paredes bronquiales, mayor en los lóbulos inferiores. No se observan imágenes de condensación. Pequeños nódulos pulmonares de 6 y 3 mm. en lóbulo medio (imagen 100 y 108), de aspecto indeterminado. Superficies pleurales y pericardio sin alteraciones. Corazón de tamaño normal. Grandes vasos mediastínicos de calibre y trayecto conservado. Linfonodos mediastínicos paratraqueales y sub-aórticos de hasta 7 mm. Pequeño foco de enostosis en segunda costilla izquierda. No se observa lesiones óseas destructivas en esqueleto torácico.
IMPRESIÓN: Engrosamiento de las paredes bronquiales de aspecto inflamatorio. Pequeños nódulos pulmonares de aspecto indeterminado.